Informe de TC de tórax

Hallazgos:
Árbol tráqueo bronquial principal permeable. Nódulo periférico de 3 mm en el segmento superior del lóbulo inferior derecho (imagen 170), sin cambios. No se observan imágenes de condensación. Superficies pleurales y pericardio sin alteraciones. Corazón de tamaño normal. Grandes vasos mediastínicos de calibre y trayecto conservados, permeables. Leve ateromatosis cálcica aórtica. Reservorio de quimioterapia en pared costal superior derecha, con catéter con extremo distal en vena cava superior. No se observan linfonodos mediastínicos aumentados de tamaño. Esqueleto torácico sin lesiones destructivas ni infiltrativas evidentes.

Impresión:
Nódulo pulmonar sin cambios. Leve ateromatosis aórtica.